TC de tórax
Descripción de hallazgos: Tráquea y bronquios fuentes permeables. Enfisema paraseptal y centrolobulillar bilateral de predominio hacia lóbulos superiores con algunas bulas apicales. Masa sólida central del lóbulo superior derecho que compromete principalmente el segmento apical del lóbulo superior derecho de 77 x 42 x 57 mm en sus diámetros anteroposterior, transverso y longitudinal respectivamente, de bordes espiculados, que se extiende al hilio, produce amputación de los bronquios del segmento apical y disminución de calibre de las estructuras vasculares, con retracción de la pleura adyacente. Opacidades sub solidas en los segmentos basales de ambos lobulos inferiores, la mayor de 20 mm en el segmento anteromedial del lóbulo inferior izquierdo. No se observa derrame pleural. Pericardio sin alteraciones. Corazón de tamaño normal. Calcificaciones coronarias. Principales vasos mediastínicos de calibre y trayecto normales, permeables. Ateromatosis cálcica aórtica y de vasos supra aórticos. Placa de superficie irregular en la aorta descendente. Linfonodo paratraqueal inferior derecho aumentado de tamaño, de 11 mm. Linfonodos hiliares derechos de hasta 11 mm. No se observan lesiones óseas infiltrativas, Secuelas de fracturas costales bilaterales.
Impresión diagnóstica: Masa sólida de aspecto neoplásico en el lóbulo superior derecho asociado a adenopatías hiliares y mediastínicas ipsilaterales. Opacidades sub solidas pulmonares bilaterales de naturaleza indeterminada. Enfisema pulmonar bilateral. Ateromatosis aorto-coronaria y de vasos supra aórticos.